TOMOGRAFÍA COMPUTADA DE TÓRAX
ANTECEDENTES CLÍNICOS: Neoplasia de cuello uterino tratada Valvulopatía aórtica operada. Bronquiectasias. Se compara con tomografía de octubre de 2014
HALLAZGOS: Tráquea y bronquios permeables. Leve engrosamiento de paredes bronquiales, menor en estudio previo. Persisten las dilataciones bronquiales cilíndricas en los segmentos basales de ambos lóbulos inferiores, más evidentes en el lado izquierdo, de similares características que en estudio previo. Bandas atelectásicas subsegmentarias basales. No se observan focos de condensación ni signos inflamatorios de la vía aérea distal. Superficies pleurales normales. Válvula aórtica protésica. Dilatación de aorta ascendente, mide 43 mm. Algunas placas de calcio escasas en la aorta y el territorio coronario izquierdo. Arteria pulmonar de calibre conservado. Corazón de tamaño normal. Linfonodos hiliares y mediastínicos sin alteraciones. Pequeña hernia hiatal por deslizamiento. Suturas metálicas esternales.
IMPRESIÓN: Bronquiectasias cilíndricas basales bilaterales de similares características. Dilatación de aorta ascendente sin cambios. Hernia hiatal.